TOMOGRAFÍA COMPUTADA DE TÓRAX
HALLAZGOS: Tráquea, bronquios principales permeables, no observo bronquiectasias. En el parénquima pulmonar no observo evidencia de enfisema ni enfermedad intersticial. En mediastino no se advierte adenopatías. Corazón y grandes vasos de calibre y trayecto normal.
IMPRESIÓN DIAGNÓSTICA: Sin hallazgos de significado patológico.